Tomografía computada de tórax

Hallazgos:
Árbol traqueo-bronquial principal permeable. Engrosamiento septal interlobulillar de predominio basal y del intersticio peribronquial. Pequeños focos de consolidación periféricos en segmento medial del LM y basal medial del LID. Cambios quirúrgicos con prótesis mecánica mitral, tubos de drenaje que ingresan por la región subxifoidea, el primero pleural derecho con extremo distal en el tercio medio del hemitórax derecho adyacente a la cisura menor, el segundo pleural izquierdo, con extremo distal en región apical y el tercero mediastínico anterior. Leve neumotórax bilateral y neumomediastino. Suturas metálicas esternales en línea media, continuas. Enfisema de las partes blandas de la pared anterior torácica. Electrodos epipericárdicos Derrame pleural bilateral leve, atelectasia pasiva bibasal. Superficie pericárdica sin alteraciones significativas Corazón de tamaño aumentado, crecimiento de aurícula izquierda. Tronco de la arteria pulmonar mide 37 mm, asociado a aumento de diámetro de las arterias segmentarias bilaterales. Grandes vasos mediastínicos de trayecto y calibre normales. Ateromatosis aórtica y de vasos supraaórticos. Adenopatía paratraqueal derecha alta de 15 mm (imagen 26) Esqueleto torácico sin lesiones traumáticas ni infiltrativas evidentes.

Impresión:
Cambios postquirúrgicos de recambio valvular mitral, leves neumotórax y neumomediastino asociados a enfisema de partes blandas de la pared torácica. Signos de hipertensión pulmonar, edema pulmonar intersticial. Derrame pleural bilateral bilateral escaso. pequeños focos de condensación periféricos en LM y LID. Cardiomegalia severa. Adenopatía mediastinica.